Descripción de hallazgos:
Árbol tráqueo-bronquial principal permeable. Grandes vasos mediastínicos de trayecto y calibre normal. Se compara con tomografía previa del 24.06.2009 y no se observa variación en el tamaño de los nódulos pulmonares bilaterales. No han aparecido nuevos nódulos pulmonares. No se observa derrame pleural. No se observa linfonodos mediastínicos aumentados de tamaño. Corazón de tamaño normal.

Impresión:
Pequeños nódulos pulmonares bilaterales, sin cambios con respecto a control previo.